TC DE TÓRAX
HALLAZGOS: Examen técnicamente adecuado, con buena opacificación de la arteria pulmonar y sus ramas. No se observan defectos de llene en el árbol arterial pulmonar compatibles con trombos. Tronco de la arteria pulmonar de 28 mm de diámetro. Extenso neumomediastino que diseca hasta ambas venas yugulares y arterias carótidaspor su aspecto más cefálico y hacia caudal contacta el diafragma. Cámaras cardiacas de tamaño conservado, con relación VD/VI < 1. Grandes vasos mediastínicos sin alteraciones. No se observan linfonodos mediastínicos aumentados de tamaño. Derrame pleural laminar a derecha. Árbol traqueo-bronquial principal permeable. Traqueocele en el aspecto postero lateral derecho de mayor tamaño que en estudio previo, mide actualmente aproximadamente 40 mm. Extensas bronquiectasias y bronquiolectasias bilaterales de predominio en el parénquima pulmonar derecho del cual se encuentra de menor volumen. No se evidencia panalización. Múltiples opacidades en vidrio esmerilado difusas bilaterales de predominio peribroncovasculares algunas con distribución en árbol en brote, asociadas a áreas parcheadas consolidación-atelectasias pleuroparenquimatosas bilaterales de predominio en ambos lóbulos superiores e inferior derecho. Esqueleto torácico sin lesiones de aspecto agresivo. espondilosis dorsal.
IMPRESIÓN DIAGNÓSTICA: Examen sin evidencias de tromboembolismo pulmonar. Extenso neumomediastino que puede reflejar perforación de bronquiectasias. Enfermedad pulmonar difusa con elementos de fibrosis asociado a opacidades en vidrio esmerilado y áreas parcheadas de consolidación - Atelectasias pleuroparenquimatosas bilaterales sugerentes de proceso inflamatorio-infeccioso.